TOMOGRAFÍA COMPUTADA DE TÓRAX
HALLAZGOS: Árbol tráqueo-bronquial principal permeable. El tronco de la arteria pulmonar se observa dilatado (3,3 cm) Patrón micronodular pulmonar de distribución perilinfática y algunas áreas de compromiso reticular intralobulillar y vidrio esmerilado, sin variaciones con respecto a control previo. Persisten algunos nodulos pulmonares pequeños, sin cambios de tamaño. No se observa derrame pleural. No se observa cambios significativos en el tamaño de los linfonodos mediastínicos. Corazón de tamaño normal. No se observa derrame pericardico
IMPRESIÓN: Control de sarcoidosis, con compromiso pulmonar y mediastinico estable. Dilatación del tronco de la arteria pulmonar, lo que puede traducir hipertensión pulmonar.